Descripción de hallazgos: Persisten dos nódulos pulmonares bilaterales, uno en el lóbulo inferior derecho en el segmento lateral y dos en el lóbulo inferior izquierdo, de discreto menor tamaño que en el estudio anterior, con variación no mayor de 1 mm. No han aparecido otros nódulos. No se observan focos de condensación. Grandes vasos del mediastino y corazón sin cambios. No se observan adenopatías hiliares o mediastínicas. Ha aumentado la extensión del compromiso óseo metastásico visualizado previamente, que compromete los mismos sitios.
Impresión: Nódulos pulmonares de discreto menor tamaño que en estudio anterior. Aumento de la extensión de las lesiones óseas escleróticas visualizadas previamente.